Tomografía computada de tórax

Hallazgos:
La aorta torácica y sus ramas se observan permeables, de adecuado calibre, sin placas de ateroma ni defectos parietales. Corazón de tamaño conservado. No se identifica derrame pericárdico. No se identifica defectos de llenado sugerentes de trombos en ramas pulmonares. El tronco de la arteria pulmonar mide 29 mm de diámetro. No se observa linfonodos mediastínicos mayores de 10 mm de diámetro. Tráquea y bronquios principales permeables. No se identifica focos de condensación en el parénquima pulmonar así como tampoco derrame pleural.

Impresión:
Examen sin hallazgos de significado patológico.